Descripción de hallazgos:
Árbol traqueo-bronquial principal permeable. Bronquiectasias cilíndricas aisladas en el lóbulo inferior izquierdo, con contenido aéreo. Pulmones sin imágenes de condensación ni nódulos sospechosos. Atelectasia subsegmentarias en lóbulo medio y segmento basal posterior izquierdo. Superficies pleurales y pericardio sin alteraciones. Corazón de tamaño normal. Grandes vasos mediastínicos de trayecto y calibre normales. No se observa linfonodos mediastínicos aumentados de tamaño. Esqueleto torácico sin lesiones destructivas ni infiltrativas evidentes.

Impresión:
Bronquiectasias aisladas en el lóbulo inferior izquierdo.